TC DE TÓRAX

DESCRIPCIÓN DE HALLAZGOS:
Árbol tráqueo-bronquial principal permeable. Grandes vasos mediastínicos de trayecto y calibre normal. Pulmones bien insuflados, sin focos de condensación. Todos los nódulos visualizados en estudio previo no presentan cambios. En especial el nódulo de mayor tamaño del LII que mide 7 mm. no presenta variaciones en morfología ni tamaño. Densidades parenquimatosas apicales bilaterales de aspecto residual. Ya no son visibles los focos de condensación y las densidades en árbol en brote descritos en examen previo. No se observa derrame pleural. Linfonodos mediastínicos de hasta 8mm de diámetro menor, algunos calcificados. Corazón de tamaño normal. Calcificaciones parietales en aorta ascendente, descendente, arco aortico y arterias coronarias.

IMPRESIÓN:
Regresión de los signos de bronquiolitis infecciosa Nódulos pulmonares bilaterales de naturaleza indeterminada, sin cambios. Ateromatosis calcificada de aorta torácica y arterias coronarias.